INFORME DE TC DE TÓRAX
HALLAZGOS: Vía aérea principal permeable. Han aparecido focos de relleno alveolar en gran parte del lóbulo inferior derecho. La atelectasia parcial del lóbulo inferior izquierdo permanece sin cambios significativos. Derrame pleural bilateral moderado, mayor a izquierda, en el segmento superior del lóbulo inferior derecho presenta un pequeño lóculo, así como en segmento apical del lóbulo superior derecho. Derrame pericárdico leve, significativamente menor que en examen previo, con un bolsillo mayor de 12 mm (versus 20 mm en examen previo). Signos de edema del tejido adiposo en mediastino anterior, en contexto postquirúrgico, sin delimitarse colecciones. Corazón y grandes vasos permeables y sin cambios. Sonda enteral con extremo distal a nivel del cardias. Catéter subclavio derecho, con extremo distal en vena cava superior. La esternotomía está continua, bien alineada, sin fracturas, presenta a nivel del manubrio una separación máxima de los fragmentos óseos de 5 mm. Aumento de volumen y densidad de las partes blandas de la pared torácica de la región esternal, concordante con los antecedentes. Acuñamiento de cuerpo vertebral dorsal medio. Resto del estudio sin variaciones significativas.